INFORME DE TC DE TÓRAX
HALLAZGOS: Aorta torácica permeable y de calibre conservado, sin imágenes parietales espontáneamente densas ni flap de disección. Troncos supraaórticos permebles. La arteria vertebral izquierda nace del cayado aórtico. Flap de disección y trombosis parcial del tronco celíaco. Adecuado contraste de arteria pulmonar y ramas segmentarias. No se observan defectos de llene sugerentes de trombos. Arteria pulmonar a nivel de la bifurcación de calibre normal. Cámaras cardiacas de tamaño normal. Árbol tráqueo-bronquial principal permeable. Pulmones sin imágenes de condensación. Nódulo pulmonar de 2 mm en segmento apical del lóbulo superior derecho. No se observa derrame pleural. No se observa linfonodos mediastínicos aumentados de tamaño. Imagen hipodensa renal derecha de 8 mm.
IMPRESIÓN: Estudio de aorta torácica dentro de límites normales. Signos de disección del tronco celiaco. Pequeño nódulo pulmonar derecho de naturaleza indeterminada.